Hallazgos:
Adecuada opacificación de la arteria pulmonar y sus ramas identificando un defecto de llene central en la rama de la arteria pulmonar para la língula superior sospechosa de un trombo. Parece menos probable un artefacto de flujo. Existe adecuado paso de contraste hacia distal. Tronco pulmonar mide 27 mm. Corazón de tamaño normal, con adecuada relación de las cámaras ventriculares (VD / VI menor de 1). Calcificaciones coronarias extensas Leve derrame pericárdico. Aorta torácica de calibre normal, con placas de ateroma calcificadas en arco y aorta descendente. En particular no identifico calcificaciones parietales significativas en aorta ascendente. Troncos vasculares supraaórticos de origen convencional, con leve calcificación en sus orígenes. Tráquea y bronquios principales permeables. Traqueocele posterolateral derecho de 14 mm, no complicado. Algunas secreciones traqueales y en bronquio interlobar derecho. No se observan focos de condensación ni nódulos pulmonares que mayores de 5 mm. Enfisema centrolobulillar confluente y mínimo paraseptal. Opacidades en vidrio esmerilado difuso, de distribución predominante central y peribroncovascular, simétricas y asociadas a engrosamiento septal liso bilateral. Leve derrame pleural bilateral, con densidad líquida y sin signos de loculación. Algunas atelectasias en ambos lóbulos inferiores. No se observan linfonodos mediastínicos aumentados de tamaño. Esqueleto tóracico sin lesiones traumáticas ni destructivas. En segmentos visibles del abdomen se observan múltiples calcificaciones vasculares y signos de atrofia renal bilateral. Catéter venoso central derecho con extremo distal en aurícula derecha.

Impresión:
Estudio angiográfico con hallazgo sospechoso de tromboembolismo pulmonar de una rama lingular de aspecto agudo, sin signos de sobrecarga ventricular derecha. Edema pulmonar. Enfisema pulmonar moderado. Derrame pleural bilateral y pericárdico de leve cuantía. Ateromatosis aortocoronaria y de troncos supraaórticos.